Tomografía computada de tórax

Hallazgos:
Árbol traqueo-bronquial principal permeable. No se observa focos de condensación. Múltiples nódulos sólidos, que presentan aumento de tamaño, a modo de ejemplo: - Nódulos del segmento posterior del lóbulo superior derecho que miden 13 mm (imagen 104; previo 10 mm) y 12 mm (imagen 90; previo 10 mm). - Nódulos en el segmento basal posterior derecho de 17 mm (imagen 154; previo 12.5 mm) y 11 mm (imagen 177; previo 10 mm). - Nódulo del segmento basal lateral izquierdo de 12 mm (imagen 170, previo 8 mm). No se identifica nuevos nódulos. Atelectasias subsegmentarias basales derechas. Superficies pleurales sin alteraciones. Corazón de tamaño normal. Leve derrame pericárdico. Grandes vasos mediastínicos de trayecto normal. Placa de ateroma calcificada del arco aórtico. Reservorio de quimioterapia en región pectoral izquierda con extremo distal de catéter en tronco venoso braquiocefálico. No se observan lesiones óseas de aspecto agresivo.

Impresión diagnóstica:
Implantes pulmonares que han aumentado significativamente de tamaño con respecto a estudio previo. Leve derrame pericárdico y leve derrame pleural derecho. Escasa ateromatosis aórtica calcificada.